TC DE TÓRAX
HALLAZGOS: El árbol tráqueo bronquial principal se observa permeable. En el lóbulo superior derecho se observa un grupo pequeño de densidades centrolobulillares con configuración en “arbol en brote” que pueden corresponder a un cuadro infeccioso en relación a la vía aérea pequeña. Discreta dilatación cilíndrica de algunas estructuras bronquiales, particularmente los lóbulos inferiores y aumento de grosor de las paredes bronquiales. Las estructuras vasculares mediastínicas no presentan alteraciones. No se observa linfonodos mediastínicos aumentados de tamaño, Cámaras cardíacas de tamaño normal.
IMPRESIÓN: Las densidades centrolobulillares descritas en el lóbulo superior derecho, pueden corresponder a un cuadro infeccioso. No es posible descartar TBC. Discreta alteración difusa d la vía aérea.